Tomografía computada de tórax
Hallazgos: Árbol tráqueo bronquial principal permeable. No se observa imágenes de condensación ni nódulos sospechosos. Superficies pleurales y pericardio sin alteraciones. Corazón de tamaño normal. Grandes vasos mediastínicos de calibre y trayecto normal, permeables. No se observan linfonodos mediastínicos aumentados de tamaño. Reservorio de quimoterapia en pared toráxica superior izquierda, con cateter con extremo distal en aurícula derecha. Esqueleto toráxico sin evidencia de lesiones traumáticas ni destructivas.
Impresión diagnóstica: Tomografía computada de tórax sin evidencia de diseminación de primario conocido.